TC DE TÓRAX
HALLAZGOS: Tráquea y bronquios principales de calibre normal. No se observa condensaciones ni nódulos sospechosos. No hay presencia de derrame pleural. Grandes vasos mediastínicos de calibre y trayecto conservado. Linfonodos mediastínicos menores de 10 mm. Corazón de tamaño normal. No se aprecia derrame pericárdico. Acentuada incurvación escoliótica dorsal de convexidad derecha. Subluxación posterosuperior esternoclavicular izquierda.
IMPRESIÓN DIAGNÓSTICA: Examen sin hallazgos de significado patológico específico.